TOMOGRAFÍA COMPUTADA DE TÓRAX

DESCRIPCIÓN DE HALLAZGOS:
Aorta torácica de calibre aumentado desde la raíz hasta la aorta ascendente. Medidas de la aorta Segmento Medida (mm) Anillo valvular aórtico 30 x 23 Porción sinusal 39 x 41 x 43 Unión sino-tubular 45 x 43 Aorta ascendente proximal 46 Aorta ascendente distal 41 Cayado 30 Istmo 30 Aorta descendente 27 Aorta infradiafragmática 25 Aorta a la altura del tronco celíaco 24 Aorta a la altura de la arteria mesentérica superior 23 Tronco de la arteria pulmonar de 27.5 mm de diámetro. Corazón de tamaño normal. Superficies pleurales y pericardio sin alteraciones. Árbol traqueo-bronquial principal permeable. Pulmones adecuadamente insuflados, sin imágenes de condensación ni nódulos mayores de 5 mm. Nódulo subsólido de 4 mm en el segmento apical del lóbulo superior derecho. Fino retículo subpleural en los segmentos posteriores de ambos lóbulos inferiores, de predominio a derecha, sin cambios. No se observan linfonodos mediastínicos, hiliares ni axilares aumentados de tamaño. Esqueleto torácico sin lesiones traumáticas ni infiltrativas. Espondilosis dorsal.

IMPRESIÓN:
Dilatación aneurismática de la raíz aórtica y de la aorta ascendente, según lo descrito. Valvulopatía aórtica cálcica. Ateromatosis aortocoronaria. Leve enfisema pulmonar. Fino retículo subpleural bibasal, inespecífico.